Hallazgos: Examen técnicamente adecuado, con buena opacificación de la arteria pulmonar y sus ramas. No se identifican defectos de llene en la arteria pulmonar ni sus ramas segmentarias evidentes. Tronco de la arteria pulmonar de 29 mm de diámetro. Cámaras cardiacas de tamaño conservado, con relación VD/VI < 1. Grandes vasos mediastínicos sin alteraciones. Las adenopatías mediastínicas descritas en examen previo, actualmente son de menor tamaño la mayor subcarinal actualmente mide 23 mm (previo 27). Leve derrame pleural derecho. Pericardio sin alteraciones. Árbol traqueo-bronquial principal permeable. Extenso foco de condensación en el LM, otros focos de relleno alveolar en los segmento basal lateral y posterior del LID. Bandas atelectásicas bibasales. Nódulos pulmonares descritos en examen previo sin cambios significativos. Esqueleto torácico sin evidencia de lesiones infiltrativas. Secuelas de fracturas costales izquierdas. Colección subfrenica derecha, actualmente sin componente aerero es de mayor tamaño que en estudios previos mide 10 x 5 cm.
Impresión: Examen sin evidencias de tromboembolismo pulmonar. Focos de condensación en lóbulo medio y lóbulo inferior derecho, de predominio en lóbulo medio, asociado a leve derrame pleural ipsilateral, sugerente de proceso infeccioso. Nódulos pulmonares bilaterales, sin cambios significativos respecto a estudio previo. Disminución de tamaño de las adenopatías mediastínicas.